TC de tórax
Hallazgos: Vía aérea principal permeable. No se observan focos de condensación ni nódulos mayores de 4 mm. Fenómenos atelectásicos en los lóbulos inferiores. No se observa derrame pleural. Grandes vasos mediastínicos de calibre conservado. Corazón de tamaño normal. Linfonodos mediastínicos de tamaño normal.
Impresión: Examen sin evidencias de compromiso secundario intratorácico.